Descripción de hallazgos: Tiroides aumentada de tamaño en forma difusa, mide 22 mm. de diámetro anteroposterior. Árbol tráqueo-bronquial principal permeable. Grandes vasos mediastínicos de trayecto y calibre normal. El tronco de la arteria pulmonar mide 25mm. La aorta ascendente mide 25mm y su porción descendente 18mm. Pulmones bien insuflados, sin imágenes de condensación ni nódulos. No se observa derrame pleural. No se observa linfonodos mediastínicos aumentados de tamaño. Corazón de tamaño normal. Remanente tímico prominente. Linfonodos axilares levemente aumentados de tamaño.
Impresión: Linfonodos axilares levemente aumentados de tamaño. Aumento de volumen de glándula tiroides de aspecto inespecífico.